TC DE TÓRAX

HALLAZGOS:
Se obtuvo adecuada representación del tronco y las ramas de arteria pulmonar. Defecto neto oclusivo con expansión del vaso en rama subsegmentaria anterior del lóbulo superior derecho compatible con tromboembolismo. No observo otros defectos en el árbol arterial pulmonar. Corazón de tamaño normal sin dilatación de VD. Aorta torácica de calibre conservado, troncos supraaórticos normales. No hay adenopatías hiliares ni mediastínicas. Superficies pleurales, pericardio sin alteraciones. Tráquea y bronquios principales permeables, pulmones poco insuflados, opacidad hipo ventilatoria basal posterior bilateral. No hay área de consolidación, masas ni nódulos pulmonares.

IMPRESIÓN:
Tromboembolismo pulmonar de aspecto agudo. No observo signos de sobrecarga del VD.